TOMOGRAFÍA COMPUTADA DE TÓRAX
HALLAZGOS: Tráquea y bronquios permeables y de calibre normal. Nódulo de 8 mm en vidrio esmerilado en el segmento apical del lóbulo superior derecho. Nódulo en vidrio esmerilado de 6 mm en el segmento posterior del lóbulo superior derecho. Nódulo de 5 mm en el segmento ápico-posterior del lóbulo superior izquierdo. No se observan focos de condensación. Superficies pleurales normales. Grandes vasos de configuración normal. La aorta ascendente mide 34 mm y la aorta descendente 21 mm. La arteria pulmonar principal mide 21 mm. Corazón de tamaño normal. Linfonodos mediastínicos, hiliares y axilares de tamaño normal.
IMPRESIÓN: Nódulos pulmonares de naturaleza indeterminada. Se sugiere controlar en tres meses. Sin hallazgos sugerentes de enfermedad linfoproliferativa en el tórax.